Informe de TC de tórax
Hallazgos: Traquea permeable, con contenido hipodenso endoluminal. Existe ocupación por material mucoso del lumen bronquial para el lóbulo medio y lóbulos inferiores. Foco de condensación atelectásico del lóbulo inferior derecho. Atelectasia parcial del lóbulo medio y lóbulo inferior izquierdo. No se observa derrame pleural ni neumotórax. Grandes vasos mediastínicos permeables. El tronco de la arteria pulmonar mide 33 mm. Corazón aumentado de tamaño, principalmente a expensas de las aurículas (AI de 8 x 9 cm). Dilatación aneurismática de 20 x 9 mm del septo interauricular. Extensas calcificaciones en el plano valvular mitral. No se observa derrame pericárdico. No se observan linfonodos mediastínicos mayores de 10 mm. Linfonodos cervicales inferiores bilaterales, el mayor de ellos a izquierda de 29 mm. Aumento de la densidad de las partes blandas de la región cervical inferior y mediastino superior, de aspecto post quirúrgico. Deformidad de la pared torácica anterior izquierda.
Impresión: Foco de condensación atelectásico basal derecho y atelectasias parcial del lóbulo medio y lóbulo inferior izquierdo con signos de obstrucción bronquial. Aumento de calibre de la arteria pulmonar. Cardiomegalia con crecimiento bi auricular y aneurisma del septo interauricular. Valvulopatía mitral. Cambios post quirúrgicos cervicales inferiores y del mediastino superior.